Tomografía computada de tórax

Hallazgos:
Árbol traqueo-bronquial principal permeable. Pulmones adecuadamente insuflados, sin imágenes de condensación. Nódulo de 2 mm en segmento apicoposterior (imagen 33), que impresiona calcificado. Opacidad nodular de 3 mm en el lóbulo superior izquierdo (imagen 74). Opacidades lineales de subpleurales en el lóbulo superior izquierdo, con pequeñas imágenes quísticas en su espesor compatibles con secuelas de neumonitis actínica. Superficies pleurales y pericardio sin alteraciones. Corazón de tamaño normal. Grandes vasos mediastínicos de trayecto y calibre normales. No se observan linfonodos mediastínicos aumentados de tamaño. Reservorio de quimioterapia en subcutáneo pectoral derecho con extremo distal en vena cava superior. Fractura no desplazada de la décima costilla izquierda, con signos de consolidación en evolución. Esclerosis en la octava costilla izquierda en su aspecto lateral y anterior, no específico.

Impresión diagnóstica:
Pequeña fractura no desplazada de la décima costilla izquierda. Lesión esclerótica de la octava costilla izquierda, inespecífica. Pequeñas imágenes nodulares izquierdas, con mayor probabilidad un hallazgo benigno.